Tomografía computada de tórax
Descripción de hallazgos: Vía aérea principal permeable. No se observa focos de condensación. Pequeños nódulos pulmonares bilaterales, el mayor de 4 mm en el segmento basal lateral del lóbulo inferior izquierdo (imagen 113). Nódulo ovalado en la cisura menor de 11 mm., posiblemente linfonodo intrapulmonar. No se observa derrame pleural. Grandes vasos del mediastino permeables y de calibre conservado. Corazón de tamaño normal. Linfonodos mediastínicos de tamaño normal. Aumento de densidad del plano muscular y tejido adiposo subcutáneo en la región dorsal derecha, con algunas burbujas de gas en su espesor. Esqueleto torácico sin lesiones destructivas. Acuñamiento de cuerpo vertebral dorsal T3.
Impresión diagnóstica: Pequeños nódulos pulmonares de naturaleza indeterminada. Cambios de aspecto postquirúrgicos en región dorsal derecha. Acuñamiento de T3.